TC de tórax

Hallazgos:
Vía aérea principal permeable. Leve engrosamiento bronquial difuso. Algunos tapones mucosos en bronquios distales del lóbulo medio. Pulmones adecuadamente insuflados, sin imágenes de condensación ni nódulos sospechosos. Atelectasias subsegmentarias basales posteriores y en lóbulo medio. Cisura accesoria de la ácigos como variante anatómica. No se identifica derrame pleural ni neumotórax. Corazón de tamaño normal, sin derrame pericárdico. Grandes vasos mediastínicos de trayecto y calibre normales. No se observan adenopatías mediastínicas. Esqueleto torácico sin lesiones de aspecto agresivo.

Impresión diagnóstica:
Finas bandas atelectasicas bibasales. Resto sin hallazgos significativos.